Informe de TC de tórax
Hallazgos: Vía aérea principal permeable. Atelectasia parcial del segmento posterior del lóbulo superior derecho, con leve dilatación bronquiolar. No se observa focos de condensación. No se identifica nódulos pulmonares sospechosos. Tenues micronódulos periféricos centrolobulillares en los lóbulos superiores, con aspecto de bronquiolitis respiratoria, posiblemente en relación con hábito tabáquico. Mínimo enfisema pulmonar. No se observa derrame pleural. Grandes vasos mediastínicos permeables y de calibre normal. Placas de ateroma parcialmente calcificadas en aorta descendente. Corazón de tamaño normal. Extensas calcificaciones en arterias coronarias. No se observa derrame pericárdico. No se observa adenopatías mediastínicas. Nódulo con densidad de tejido adiposo en músculo de la pared torácica lateral derecha, de 37 x 21 mm. Esqueleto sin lesiones infiltrativas.
Impresión: Atelectasia parcial del lóbulo superior derecho. Ateromatosis aortocoronaria. Mínimo enfisema pulmonar. Nódulo de estirpe lipomatosa intramuscular de la pared torácica derecha, posiblemente lipoma.